Informe de TC de tórax
Descripción de hallazgos: Árbol tráqueo-bronquial principal permeable. Grandes vasos mediastínicos de trayecto y calibre normal. Calcificaciones parietales en arco aórtico. Pulmones bien insuflados, sin imágenes de condensación. Persiste nódulo de 4 mm ubicados en segmento basal anteromedial del lóbulo inferior izquierdo. Se ha hecho evidente un nódulo en vidrio esmerilado de 4 mm en el segmento apical del lóbulo superior derecho que era tenuemente visible previamente, sin cambios con respecto a examen previo. No se identifican nuevos nódulos. No se observa derrame pleural ni neumotórax. No se observa linfonodos mediastínicos aumentados de tamaño. Corazón de tamaño normal.
Impresión: Control de nódulos pulmonares sin cambios con respecto a examen previo.